Descripción de hallazgos:
Árbol traqueobronquial permeable. Pulmones, sin imágenes de condensación. Se ha resuelto el derrame pleural izquierdo y el derrame pericárdico. Corazón aumentado de tamaño a expensas de dilatación e hipertrofia ventricular izquierda. Imagen lineal hipodensa subendocárdica en el tercio basal del VI, de aspecto secuelar isquémico. Grandes vasos mediastínicos de trayecto y calibre normales. Placas ateromatosas calcificadas en arco aórtico y aorta descendente, arterias coronarias y troncos supraaórticos. Prótesis valvulares aórtica y mitral. No se observa colecciones perivalvulares. Prótesis de raíz aórtica, sin variaciones. Leve disminución de tamaño de adenopatías mediastínicas. Persisten pequeñas adenopatías axilares. Cambios de aspecto postquirúrgico en el mediastino anterior. Esqueleto torácico sin lesiones infiltrativas. Alambres de esternotomía. Electrodos epicárdicos en aurícula y ventrículo derechos. Se ha retirado el catéter venoso central subclavio izquierdo. Nódulo tiroideo izquierdo posterior, de 17 mm. Quistes renales bilaterales de hasta 20 mm, sin cambios.